TC DE TÓRAX
DESCRIPCIÓN DE HALLAZGOS: Se observa importante disminución del derrame pleural derecho. Persiste un lóculo basal póstero-lateral que se extiende hacia craneal en situación póstero-medial hasta la altura del arco aórtico aproximadamente. Se observa aumento de grosor del intersticio axial peribroncovascular en relación a los bronquios del lóbulo superior, medio e inferior , extendiéndose este aumento de grosor hacia los bronquios segmentarios. En el lóbulo medio y lóbulo superior se observa abundantes septos engrosados. Imágenes densas en la superficie pleural derecha posterior ¿pleurodesis? La masa del lóbulo medio se observa de mayor tamaño en relación a TAC previo, mide aproximadamente 4,3 cm en el eje mayor. No se observa variaciones en los linfonodos mediastínicos. Placas calcificadas en las paredes aórticas. Calcificaciones en las arterias coronarias. Cámaras cardiacas de tamaño normal. En rama segmentaria basal ántero-medial del lóbulo inferior izquierdo y en ramas segmentarias de ambos lóbulos superiores se identifican defectos de llenado compatibles con trombos.
IMPRESIÓN: Control de Ca pulmonar., con discreto crecimiento de la masa del lóbulo medio. Septos engrosados en el pulmón derecho que posiblemente corresponde a linfangitis Ca. Tromboembolismo pulmonar.